INFORME DE TC DE TÓRAX
HALLAZGOS: Adecuado contraste de la arteria pulmonar y sus ramas, no se observaron defectos de llenado compatibles con trombos. El tronco arteria pulmonar de calibre normal, mide 28 mm. Corazón aumentado de tamaño a expensas de las cámaras derechas y la aurícula izquierda. Aparente hipertrofia del VD, la pared alcanza 5 mm en este estudio no gatillado. No se observa derrame pericárdico. Gruesas calcificaciones pericárdicas difusas. Calcificaciones en arterias coronarias, aorta y origen de los troncos supraaórticos. Dilatación de las venas cavas. Pequeña hernia hiatal por deslizamiento. No se observa derrame pleural. Linfonodos mediastínicos prevasculares izquierdos, subaórticos, paratraqueales inferiores y del ligamento pulmonar derechos, subcarinales e hiliares derechos de hasta 15 mm. Vía aérea principal permeable, pequeño divertículo traqueal posterolateral derecho, algunas secreciones en la tráquea superior. Vidrio esmerilado y retículo bilateral parcheado peribroncovascular y periférico, con discreto predominio medio basal, asociados a bronquiectasias y bronquiolectasias por tracción, sin panalización. están opacidades además tienen una apariencia en "mosaico", con algunos lobulillos de menor densidad, que podrían traducir atrapamiento aéreo. No se observa nódulos de carácter sospechoso. Nodulillos calcificados bibasales, benignos. Sin lesiones óseas de carácter agresivo. Hígado aumentado de tamaño, a expensas del lóbulo izquierdo.
IMPRESIÓN DIAGNÓSTICA: Sin evidencias de tromboembolismo pulmonar. Dilatación de cámaras cardíacas derechas y la aurícula izquierda. Extensa calcificación pericárdica, considerar pericarditis constrictiva. Ateromatosis aortocoronaria. Enfermedad pulmonar difusa con fibrosis, con patrón inconsistente con neumonía intersticial usual. Considerar entre los diagnósticos diferenciales neumonitis por hipersensibilidad crónica. Adenopatías hiliares derechas y mediastínicas. Hepatomegalia. Pequeña hernia hiatal.